INFORME DE TC DE TÓRAX

DESCRIPCIÓN DE HALLAZGOS:
Árbol traqueo bronquial principal permeable. Leve engrosamiento bronquial. Ascenso diafragmático izquierdo. No se observa focos de condensación. Los nódulos visibles en el examen previo en el segmento anterior del lóbulo superior derecho (Imagen 136), en el segmento basal medial del lóbulo inferior derecho (Imagen 255) y en el lóbulo medio (Imagen 219), no han variado significativamente de tamaño. Linfonodos intrapulmonares bilaterales sin cambios. Persiste el área focal de fibrosis en la base pulmonar derecha, caracterizada por tenue retículo periférico y algunas bronquiolectasias por tracción. No se observa derrame pleural. Corazón de tamaño normal. Calcificaciones coronarias. Dilatación aorta ascendente, mide 42 mm. Placas ateromatosas calcificadas en aorta. No se observan linfonodos mediastínicos mayores de 10 mm. Esqueleto torácico sin evidencias de lesiones traumáticas ni destructivas, con algunos cambios degenerativos. En las porciones visibles del abdomen se observan algunos quistes renales a izquierda.

IMPRESIÓN:
Pequeños nódulos pulmonares inespecíficos, sin cambios. Área focal de fibrosis basal derecha, sin variaciones. Quistes renales a izquierda.